TC de tórax

Antecedentes:
Neoplasia de colon. Insuficiencia renal.

Hallazgos:
Tráquea y bronquios permeables. No se observan focos de condensación. Tenues opacidades en vidrio esmerilado las regiones superiores con opacidad nodular mejor definida de 5 mm en el lóbulo superior izquierdo. Nódulo de 3 y 2 mm en el lóbulo superior izquierdo (imagen 132 y 151 respectivamente). No se observan focos de condensación ni nódulos sospechosos. Escasos quistes enfisematosos en segmentos superiores. En la regiones inferiores se observa aumento atenuación en vidrio esmerilado y opacidades lineales que se distribuyen principalmente hacia posterior, en algunas zonas con respeto subpleural. Bandas atelectásicas subsegmentarias basales izquierdas. Superficies pleurales normales, sin engrosamientos o derrame. Aorta torácica y arteria pulmonar de calibre conservado. Corazón de tamaño normal. No se observan adenopatías mediastínicas o hiliares. Estructura ósea sin lesiones destructivas o infiltrativas. Cambios degenerativos de columna dorsal.

Impresión diagnóstica:
Pequeña opacidad nodular en vidrio esmerilado y pequeños nódulos izquierdos inespecíficos. Reticulado subpleural basal bilateral que podría corresponder a un hallazgo normal para la edad del paciente.